TC de tórax

Hallazgos:
Examen técnicamente adecuado, con buena opacificación de la arteria pulmonar y sus ramas Ha disminuido el trombo de la rama derecha de la arteria pulmonar, persistiendo el compromiso de la arteria pulmonar izquierda y las ramas para el segmento ápico posterior del LSI, de la língula y lóbulo inferior izquierdo Ha aparecido moderado-severo derrame pleural izquierdo, con signos de loculación y realce periférico. En su espesor se observa imagenes sugerentes de coágulos. Extenso infarto pulmonar del LII y otro pequeño en LSI. Dilatación del tronco de la arteria pulmonar hasta 41 mm, sin cambios. No se identifica alteración en la relación de cámaras cardiacas, con relación VD/VI < 1. No se observa derrame pericárdico. Ateromatosis coronaria. Resto de los grandes vasos mediastínicos sin alteraciones. Ateromatosis aórtica. Opacidades en vidrio esmerilado en lóbulo superior derecho por hipoinsuflación. Atelectasias subsegmentarias basales ipsilaterales. No se identifica el nódulo pulmonar de 7 mm del LSI descrito en estudio previo. No se observan linfonodos mediastínicos aumentados de tamaño. Esqueleto torácico sin lesiones traumáticas ni infiltrativas evidentes. Sonda enteral con extremo distal infradiafragmático. Catéter venoso central yugular derecho con extremo en vena cava superior.

Impresión:
Signos de tromboembolismo pulmonar agudo, con imagenes sugerentes de infarto. Moderado-severo derrame pleural izquierdo loculado de aspecto hemático. El realce periférico puede estar en ese contexto, sin poder descartar sobreinfección. Importante dilatación del tronco de la arteria pulmonar, sin cambios. Ateromatosis aortocoronaria.